TC de tórax

Hallazgos:
Examen técnicamente adecuado, con buena opacificación de la arteria pulmonar y sus ramas. No se observan defectos de llene en el árbol arterial pulmonar compatibles con trombos. Tronco de la arteria pulmonar de 24 mm de diámetro. Cámaras cardiacas de tamaño conservado, con relación VD/VI < 1. Grandes vasos mediastínicos de calibre y trayecto conservados. Escasas placas calcificadas en arco aórtico y en arteria subclavia izquierda. No se observan linfonodos mediastínicos aumentados de tamaño. Pericardio sin alteraciones. No se observa derrame pleural. Árbol traqueo-bronquial principal permeable. Leve engrosamiento bronquial. Pulmones parcialmente insuflados. No se observan imágenes de condensación ni nódulos mayores de 4 mm. Pequeños nódulos sólidos de 3 mm apicales derechos (imagen 67 e imagen 89), inespecíficos. Opacidad en vidrio esmerilado parcheado y tenue engrosamiento septal en bases pulmonares, con leve predominio a izquierda. Atelectasia parcial del lóbulo medio de aspecto cicatricial, con nódulo calcificado de 6 mm. Banda atelectásica en língula. Esqueleto torácico sin lesiones traumáticas ni infiltrativas evidentes. Cambios degenerativos en columna dorsal.

Impresión diagnóstica:
Examen sin evidencias de tromboembolismo pulmonar. Las opacidades en vidrio esmerilado y engrosamiento bronquial pueden estar en contexto de un proceso inflamatorio- infeccioso. Ateromatosis aórtica y de vasos supraaórticos.